Tomografía computada de tórax

Hallazgos:
Examen limitado por artefacto de movimiento respiratorio y adquisición en espiración. Árbol tráqueo bronquial principal permeable. Obstrucción por contenido hipodenso de los bronquios para los segmentos basales lateral y anteromedial del lóbulo inferior izquierdo. No se observa focos de condensación. Opacidades reticulares subpleurales bilaterales, con algunas zonas de tenue vidrio esmerilado. No se observa panal. Engrosamiento del intersticio axial, con algunas zonas de opacidades lineares finas periféricas y septos interlobulillares. Atelectasia del segmento basal anteromedial del lóbulo inferior izquierdo. Derrame pleural bilateral leve, mayor a derecha. Corazón aumentado de tamaño, pericardio sin alteraciones. Grandes vasos mediastínicos de trayecto normal, con arteria pulmonar de 34 mm de diámetro. Placas de ateroma calcificadas en arco aórtico, aorta descendente, vasos supraaórticos y coronarias. No se observa linfonodos mediastínicos mayores de 10 mm. Esqueleto torácico con acentuación de la cifosis dorsal y lesiones degenerativas. Alteración difusa de la densidad ósea, sugerente de hiperparatiroidismo. Lesión hipodensa de 22 mm en el segmento hepático III, posiblemente quiste. Riñones disminuidos de tamaño, con algunos quistes bilaterales. Aumento densidad tejido adiposo subcutáneo de la pared toracoabdominal y mesentérico, compatible con edema.

Impresión diagnóstica:
Derrame pleural bilateral, mayor a derecha. Enfermedad pulmonar intersticial, con signos de edema sobreagregado. Atelectasia parcial del lóbulo inferior izquierdo, con signos de obstrucción bronquial, posiblemente por secreciones. Cardiomegalia. Signos de hipertensión pulmonar. Ateromatosis aortocoronaria y de vasos supraaórticos.